INFORME DE TC DE TÓRAX

HALLAZGOS:
Aorta torácica de calibre y trayecto conservados. Mide: - Aorta ascendente: 23 mm - Arco aórtico: 24 mm. - Aorta descendente: 22 mm. Ateromatosis aórtica y vasos supraaórticos mixta. No identifico imágenes sugerentes de disección ni hematoma mural. Tronco de la arteria pulmonar de 31 mm de diámetro. Corazón de tamaño aumentado a expensas de cavidades izquierdas. Ateromatosis vasos coronarios. Se identifican menor realce de la pared miocárdica apical y septal. No se identifica derrame pericárdico. Adenopatía paratraqueal superior derecha de 10 m. Árbol traqueo-bronquial principal permeable. Tubo traqueal bien posicionado. Múltiples focos de condensación ni mide esmerilado de distribución difusa bilateral y engrosamiento septal liso bilateral. Bronquiectasias por tracción y panal de abeja en el lóbulo inferior derecho. Moderado derrame pleural bilateral. Cambios degenerativos en columna vertebral. Nódulo lóbulo tiroideo derecho, de 6 mm. Incidentalmente se identifica riñón izquierdo de tamaño y grosor parenquimatoso.

IMPRESIÓN:
Cardiomegalia. Ateromatosis aortocoronaria vasos supraaórticos. Los hallazgos descritos en el parénquima pulmonar pueden ser vistos en neumonía por COVID, pero no son específicos y pueden estar presentes también en otras patologías Derrame pleural bilateral. Bronquiectasias por tracción e imágenes sugerentes de panal de abeja que podrían reflejar fibrosis, sin embargo, se sugiere reevaluar una vez controlado en el cuadro agudo actual. Adenopatía paratraqueal derecha. Nódulo tiroideo derecho de 6 mm, derrame caracterización complementar con ecografía. Disminución del tamaño renal izquierdo.